HALLAZGOS:
Árbol tráqueo-bronquial principal permeable. Grandes vasos mediastínicos de trayecto y calibre normal. Tronco de arteria pulmonar mide 28 mm. Corazón de tamaño normal. Pulmones bien insuflados, sin imágenes de condensación. Nódulo pulmonar de 2 mm en segmento posterior de LSD, sin cambios. No se observa derrame pleural. No se observa linfonodos mediastínicos aumentados de tamaño.

IMPRESIÓN DIAGNÓSTICA:
Nódulo pulmonar en LSD sin cambios con respecto a examen previo.